TOMOGRAFÍA COMPUTADA DE TÓRAX
DESCRIPCIÓN DE HALLAZGOS: Tráquea y bronquios principales permeables. Escasas secreciones traqueales. No se identifican imágenes de condensación. Diminución de volumen de ambos lóbulos inferiores, con ascenso del hemidiafragma y bandas atelectásicas subsegmentarias bilaterales en ambas bases, con mayor compromiso de lóbulos inferiores, língula y lóbulo medio. Pequeño nódulo de 5 mm apical izquierdo (imagen 35), inespecífico. No se observan otros nódulos pulmonares mayores de 4 mm. Pequeños granulomas calcificados izquierdos, de 2 mm. Grandes vasos mediastínicos de calibre y trayecto normal. Troncos supraaórticos permeables, con finas calcificaciones en origen del tronco arterioso braquiocefálico. Corazón de tamaño normal. Pericardio sin alteraciones. No se observa derrame pleural. No se identifican linfonodos mediastínicos mayores 10 mm. Linfonodo en ligamento pulmonar inferior a izquierda de 6 mm. Esqueleto torácico sin lesiones agresivas evidentes. Cambios degenerativos columna dorsal. Sonda enteral cursando por esófago torácico, con extremo distal infradiafragmático.
IMPRESIÓN DIAGNÓSTICA: Mínima ateromatosis en troncos vasculares supraaórticos. Atelectasias bibasales.